TC de tórax

Hallazgos:
En este estudio no angiográfico, persisten defectos de llene en ramas de la arteria pulmonar para los segmentos basales de ambos lóbulos inferiores, más evidente a izquierda. Se ha resuelto el derrame pericárdico y pleural. Ha aparecido neumopericardio y neumomediastino, que se extiende hacia la pared torácica anterior como enfisema subcutáneo pre-esternal. Sin colecciones líquidas evidentes. Adenopatías prevascular, paratraqueales inferiores y subcarinal, de hasta 21 mm en su eje menor, algunas con centro hipodenso. Adenopatías hiliares bilaterales de hasta 20 mm a derecha. Adenopatías cervicales inferiores bilaterales, la mayor a derecha, con centro hipodenso, de 18 mm. Se han resuelto las imágenes en vidrio esmerilado en segmentos basales posteriores de los lóbulos inferiores y língula. Persisten focos de condensación-atelectasia subpleurales en segmento basal anterior del LID y basales anteromedial y lateral del LII. Atelectasias subsegmentarias bibasales. Opacidades irregulares en el segmento lingular, de aspecto residual. Persiste enfisema pulmonar paraseptal y centroacinar bilateral. En el segmento apical del LSD se identifican dos nódulos sólidos, de 4 y 8 mm. Adyacente a ellos existe una imagen paravertebral derecha, entre T2 y T3, con densidad de partes blandas, pseudonodular, de aproximadamente 29 x 10 x 24 mm en sus ejes principales, presente en estudio previo, sin cambios. Imagen nodular con microcalcificaciones en la mama derecha. Quistes hepáticos bilaterales e imagen hipervascular en el lóbulo hepático derecho, sin cambios. Resto del examen sin variaciones que consignar.

Impresión diagnóstica:
Tromboembolismo pulmonar bilateral de aspecto subagudo, sin signos de sobrecarga ventricular derecha. Neumopericardio y neumomediastino. Valorar en contexto clínico. Nódulos pulmonares derechos e imagen nodular paravertebral derecha, de naturaleza indeterminada, sin cambios respecto a estudio previo. Adenopatías cervicales, mediastínicas e hiliares. Focos de condensación-atelectasia en ambos lóbulos inferiores. Enfisema pulmonar. Imagen nodular y microcalcificaciones en la mama derecha. Quistes hepáticos e imagen hipervascular hepática.